TC DE TÓRAX
HALLAZGOS: Adecuado contraste de la arteria pulmonar y sus ramas. No se observa defectos de llene sugerentes de trombos. Tronco arterial pulmonar de calibre normal, mide 27 mm. Aorta torácica permeable y de calibre conservado, con algunas placas de ateroma parcialmente calcificadas parietales. Corazón de tamaño levemente aumentado. Aumento de grosor de las paredes del VI. Calcificaciones coronarias. No se observa linfonodos mayores de 10 mm. Moderado derrame pleural derecho, sin signos de organización y derrame laminar a izquierda. Vía aérea principal permeable. Extenso vidrio esmerilado en los lóbulos superiores, mayor a izquierda. Otros pequeños focos de vidrio esmerilado en lóbulo medio y lóbulo inferior izquierdo. No se observa condensaciones ni nódulos de aspecto sospechoso. Atelectasia parcial del lóbulo inferior derecho. Esqueleto torácico sin lesiones infiltrativas.
IMPRESIÓN: Sin evidencias de tromboembolismo pulmonar. Derrame pleural derecho moderado. Vidrio esmerilado bilateral en los lóbulos superiores, inespecífico, pudiera ser de origen inflamatorio o traducir edema pulmonar. Ateromatosis aortocoronaria. Cardiomegalia leve e hipertrofia ventricular izquierda.